TOMOGRAFÍA COMPUTADA DE TÓRAX
HALLAZGOS: Disminución de volumen del campo pulmonar izquierdo. Nódulo de 3 mm. en segmento anterior del lóbulo superior derecho permanece sin variación. No se observa nuevos nódulos pulmonares no calcificados. Nódulo densamente calcificado en segmento ápico posterior de lóbulo superior izquierdo, no ha variado significativamente. En el mediastino no se observa adenopatías, aorta torácica de calibre y trayecto normal, al igual que la arteria pulmonar. No observo alteraciones pericárdicas. Linfonodos calcificados en hilio pulmonar izquierdo y paratraqueal inferior izquierdo.
IMPRESIÓN: Control de nódulo pulmonar derecho, que ha permanecido estable. Granuloma del lóbulo superior izquierdo sin variación.